Informe de TC de tórax
Descripción de hallazgos: Árbol traqueo-bronquial principal permeable. Engrosamiento bilateral de las paredes de los bronquios segmentarios basales, mínima dilatación cilíndrica de bronquios del LII. Nódulo de 5 mm en el segmento lateral del LM Nódulo subsolido de 4 mm en LSD. Superficies pleurales y pericardio sin alteraciones. Corazón de tamaño normal. Grandes vasos mediastínicos de trayecto y calibre normales. El tronco de la arteria pulmonar mide 24 mm. Ateromatosis cálcica aórtica, de vasos supraaórticos y de arterias coronarias. No se observan linfonodos mediastínicos aumentados de tamaño. Esqueleto torácico sin lesiones. Hígado con disminución difusa de su densidad Signos de tiroidectomía derecha.
Impresión diagnóstica: Leves cambios parietales de la vía aérea de aspecto inflamatorio. Nódulos pulmonares de aspecto indeterminado Esteatosis hepática Ateromatosis aórtica, de vasos supraaórticos y de arterias coronarias